Informe de TC de tórax

Descripción de hallazgos:
Árbol traqueo-bronquial principal permeable. Leve engrosamiento difuso de las paredes bronquiales. Leve enfisema pulmonar centrolobulillar. Tenue patrón de atenuación en mosaico pulmonar bilateral, con menor número de estructuras vasculares en las áreas de menor densidad. No se identifica focos de condensación ni nódulos mayores de 5 mm. No se observa engrosamiento ni derrame pleural. Tampoco hay neumotórax. Corazón de tamaño normal. No se observa engrosamiento ni derrame pericárdico. Grandes vasos mediastínicos de trayecto y calibre conservados. No se observa adenopatías hiliares ni mediastínicas. No se observa lesiones óseas traumáticas ni destructivas en el esqueleto torácico.

Impresión:
Algunos signos sugerentes de bronquiolitis constrictiva.